INFORME DE TC DE TÓRAX
DESCRIPCIÓN DE HALLAZGOS: Árbol traqueo-bronquial principal permeable, con algunas secreciones en el lumen de la tráquea. Tubo endotraqueal con extremo a 60 mm de la carina. Derrame pleural bilateral de moderada cuantía a derecha y leve a izquierda, con densidad de líquido, asociado a atelectasia completa de los lóbulos inferiores. Atelectasias subsegmentarias en lóbulo medio y língula. Nódulo sólido de 8 mm paracisural en el LSD. No se observan linfonodos mediastínicos mayores de 10 mm. Corazón de tamaño normal. Pericardio sin alteraciones. Tronco de la arteria pulmonar levemente aumentado de calibre, mide 31 mm. Catéter venoso central derecho con extremo posicionado en vena cava superior. Esqueleto torácico normal. Sonda enteral con su extremo en estomago.
IMPRESIÓN: Moderado derrame pleural derecho y leve a izquierda, asociado a atelectasia de los lóbulos inferiores. Nódulo de aspecto indeterminado en LSD.